TC de tórax
Descripción de hallazgos: Tráquea y grandes bronquios permeables. Parénquima pulmonar poco insuflado, presentando banda parenquimatosa retractiles en ambos lóbulos superiores mayor a derecha, de aspecto residual. No observo imagen de condensación. No hay derrame pleural. Leve derrame pericárdico. Cardiomegalia global. Calcificación severa de los vasos coronarios, el arco y el segmento descendente de la aorta torácica. Marcapaso con caja en pared torácica superior izquierda, electrodo en la región apical del VD. Dilatación severa del tronco arteria pulmonar 42 mm. No observo adenopatías mediastínicas.
Impresión: No se demostró foco de condensación pulmonar parenquimatosa. Cardiomegalia global, signos de hipertensión pulmonar. Ateromatosis cálcica aórtica y coronaria. Leve derrame pericárdico. Secuelas parenquimatosas lineales en ambos lóbulos superiores.